TC de tórax

Descripción de hallazgos:
Examen técnicamente adecuado, con buena opacificación de la arteria pulmonar y sus ramas. No se observan defectos de llene en el árbol arterial pulmonar compatibles con trombos. Tronco de la arteria pulmonar de 26 mm de diámetro. Cámaras cardiacas de tamaño conservado, con relación VD/VI < 1. Grandes vasos mediastínicos sin alteraciones. Linfonodos mediastínicos prominentes. Leve derrame pleural derecho. Pericardio sin alteraciones. Árbol traqueo-bronquial principal permeable. Se ha resuelto el foco de condensación del segmento lateral del lóbulo medio, persistiendo algunas bandas atelectásicas subsegmentarias remanentes. Han aparecido dos focos de condensación izquierdos: uno en el segmento inferior de la língula y otro en el segmento basal lateral del LII. Esqueleto torácico sin lesiones.

Impresión:
Examen sin evidencias de tromboembolismo pulmonar agudo. Focos de condensación izquierdos en la língula y en el LII.